Descripción de hallazgos:
Examen técnicamente adecuado, con opacidad suficiente de la arteria pulmonar y sus ramas. Arteria pulmonar y sus ramas principales se observan permeables, sin identificarse imágenes con defecto de llene luminal que sugieran trombos. Aorta de calibre normal. Placas de ateroma calcificadas en aorta y coronarias. El tronco de la arteria pulmonar mide hasta 25 mm de calibre. La relación VD/VI es menor a 1. Tráquea y bronquios principales permeables. Pulmones adecuadamente insuflados. No se observa focos de condensación. Pequeña banda de atelectasia en lóbulo medio. No se observan nódulos. Pleuras y pericardio impresionan normales. Corazón de tamaño levemente aumentado. Linfonodos en ventana aortopulmonar y paratraqueal derecho inferior de hasta 9 mm en su eje corto. Linfonodo paraesofágico izquierdo de 8 mm en su eje corto. Resto de linfonodos hiliares y mediastínicos de aspecto y tamaño normal. Esqueleto torácico sin lesiones infiltrativas evidentes. Herniación discal de T11.

Impresión:
Examen sin evidencia de trombos en territorio de la arteria pulmonar y sus ramas principales. Linfonodo en ventana aortopulmonar y paraesofágico levemente aumentados de tamaño.